Informe de TC de tórax

Hallazgos:
Examen técnicamente adecuado, con buena opacificación de la arteria pulmonar y sus ramas. No se observan defectos de llene en el árbol arterial pulmonar compatibles con trombos. Tronco de la arteria pulmonar de 31 mm de diámetro. Cámaras cardiacas de tamaño conservado, con relación VD/VI < 1. Grandes vasos mediastínicos sin alteraciones evidentes. Se identifica un catéter venoso central yugular derecho, con extremo distal en vena cava superior. Adenopatía paratraqueal inferior derecha de 12 mm. No se observa derrame pleural ni pericárdico. Árbol traqueo-bronquial principal permeable. Engrosamiento difuso de las paredes bronquiales, principalmente de bronquios segmentarios, asociado a tapones mucosos para los bronquios de los segmentos basales. Se asocia a nódulos en vidrio esmerilado con morfología de “árbol en brote” de predominio en los segmentos basales de ambos lóbulos inferiores. No se identifican imágenes de condensación. Cambios degenerativos de columna dorsal.

Impresión diagnóstica:
Examen sin evidencias de tromboembolismo pulmonar. Leve dilatación de la arteria pulmonar. Hallazgos compatibles con bronquiolitis infecciosa. Adenopatía paratraqueal inferior derecho.